TOMOGRAFÍA COMPUTADA DE TÓRAX
DESCRIPCIÓN DE HALLAZGOS: Árbol traqueobronquial principal se observa de calibre normal, permeable. El nódulo apical que anteriormente medía 7 mm actualmente mide 15 mm aproximadamente y el que medía 10 mm actualmente mide 2,6 cm , apareciendo además extenso engrosamiento pleural nodular adyacente a él. Han aparecido nuevos nódulos ubicados en el segmento apical del LSD, de 3 mm en el posterior del LSD, y cuatro de 3 mm, 4 mm , 6 mm y 11 mm en el superior del LID. No se observa linfonodos mediastínicos mayores a 10 mm. No se identifican imágenes sugerentes de condensación. Corazón de tamaño normal, no se observa derrame pericárdico. No se observa derrame pleural ni signos de neumotórax.
IMPRESIÓN: Control de Ca de colon con aumento de los nódulos anteriormente descritos y aparición de nuevos en pulmon derecho.